Hallazgos: Tráquea y bronquios principales permeables. No se observa imagen de condensación ni nódulos pulmonares. Atelectasias subsegmentarias bilaterales de predominio basal. No se observa neumotórax ni derrame pleural. Corazón de tamaño normal. Pericardio sin alteraciones. Calcificación de arteria coronaria izquierda. No se observan linfonodos mediastínicos aumentados de tamaño. Fracturas antiguas de los arcos posteriores izquierdos de la 9ª a 11ª costilla .
Impresión: Ateromatosis coronaria izquierda.